TC DE TÓRAX
HALLAZGOS: Árbol traqueo bronquial permeable. Pulmones adecuadamente insuflados, no se observan imágenes de condensaciones ni nódulos pulmonares. Atelectasia subsegmentaria basal izquierda. Superficies pleurales y pericardio sin alteraciones. Corazón de tamaño normal. Grandes vasos mediastínicos de trayecto y calibre normales. No se observa linfonodos mediastínicos aumentados de tamaño. Esqueleto torácico sin lesiones.
IMPRESIÓN DIAGNÓSTICA: Examen sin hallazgos patológicos.